TOMOGRAFÍA COMPUTADA DE TÓRAX
HALLAZGOS: Cánula de traqueostomía bien posicionada. Vía venosa por vía supraclavia izquierda con extremo distal en tronco venoso. Tronco de la arteria pulmonar de calibre normal, permeable al igual que las ramas principales. Se observa un defecto de lleno con dilatación del lumen arterial en las ramas segmentaria posterior para el lóbulo superior derecho. También existen defectos de llene mal delimitado en la rama anterior de este mismo lóbulo y la rama basal lateral del lóbulo inferior izquierdo, estos dos últimos no categóricos pues hay artefacto de movimiento. Aorta torácica de calibre normal, tortuosa. Corazón de tamaño dentro de límites normales, la relación de diámetro entre el ventrículo derecho - ventrículo izquierdo es menor a 1. Existe calcificaciones en el anillo mitral. Derrame pericárdico laminar. Derrame pleural bilateral laminar a izquierda y leve a derecha. La tráquea y bronquios principales impresionan permeables. Ambos campos pulmonares presentan fenómenos atelectásicos en las bases, existiendo imagen de relleno alveolar propiamente tal a nivel del lóbulo inferior derecho. Finas densidades reticulares que pueden traducir compromiso pulmonar intersticial en ambos campos. Imágenes nodulares mal delimitadas por artefacto de movimiento respiratorio, un 6 mm en el segmento anterior del lóbulo superior derecho y una de 4 mm en el segmento lateral del lóbulo medio. Los cortes que incluyen abdomen muestran importante ascitis y signos de daño hepático crónico.
IMPRESIÓN: Tromboembolismo pulmonar de ramas segmentarias a derecha, no observo signos tomográficos de hipertensión pulmonar ni sobre carga del ventrículo derecho. Derrame pleural derecho. Atelectasia bi basal, signos de focos de relleno alveolar en el lóbulo inferior derecho. Nódulos pulmonares de pequeño tamaño, no calcificados. Leve derrame pericárdico. Importante ascitis, signos de daño hepático crónico.